Informe de TC de tórax
Hallazgos: Árbol traqueobronquial principal permeable. Engrosamiento de las paredes e impactación mucosa bronquial en el lóbulo inferior derecho. Masa irregular parahiliar derecha, en relación a la cisura menor, de baja densidad, con paso de vasos sanguineos en su interior, que determina disminución de volumen del lóbulo superior derecho y medio, asociado a disminución del calibre de bronquio fuente y bronquios lobares respectivos. Atelectasia basal lateral izquierda. No se observan focos de condensación. Densidades en vidrio esmerilado y nodulares centrolobulillares en la periferia del lóbulo inferior derecho. No se observa derrame pleural. Dilatación de arteria bronquial derecha, con origen en aorta descendente a nivel del sexto cuerpo vertebral dorsal, con dirección región bronquial adyacente a la lesión descrita. Resto de vasos mediastínicos de trayecto y calibre conservado. Ateromatosis calcificada aórtica y de vasos supraaórticos. Corazón de tamaño normal. Calcificaciones en el anillo mitral. No se observa derrame pericárdico. Adenopatías mediastínicas paratraqueales inferiores izquierdas de hasta 12 mm. Linfonodos cervicales inferiores y paratraqueales superiores izquierdos de hasta 7 mm. Resto del examen sin cambios significativos.
Impresión: Masa para hiliar derecha con disminución del volumen del lóbulo superior derecho y lóbulo medio, asociado a adenopatías mediastínicas. Considerar origen neoplásico. Dilatación de arteria bronquial derecha. Resto del examen sin cambios significativos.